TC DE TÓRAX
DESCRIPCIÓN DE HALLAZGOS: Examen técnicamente adecuado, con buena opacificación de la arteria pulmonar y sus ramas. No se observan defectos de llene en el árbol arterial pulmonar compatibles con trombos. Tronco de la arteria pulmonar aumentado de calibre, mide 32 mm de diámetro. Cámaras cardiacas de tamaño conservado, con relación VD/VI < 1. Grandes vasos mediastínicos sin alteraciones. Catéter venoso central yugular derecho con extremo distal en vena cava superior. No se observan linfonodos mediastínicos aumentados de tamaño. Derrame plueral bilateral, moderado a izquierda y leve a derecha. Árbol traqueo-bronquial principal permeable. Atelectasias bibasales mayores a izquierda. Enfisema paraseptal apical bilateral de predominio derecho. No se observan imágenes de condensación ni nódulos sospechosos. Esqueleto torácico sin lesiones traumáticas ni infiltrativas evidentes. Colecciones abdominales periesplenicas y perigástricas.
IMPRESIÓN: Examen sin evidencias de tromboembolismo pulmonar. Derrame pleural bilateral mayor a izquierda. Atelectasias bibasales. Leve enfisema apical bilateral. Colecciones abdominales.